TC de tórax
Descripción de hallazgos: Árbol traqueo-bronquial principal permeable, con algunas impactaciones mucosas en la vía aérea periférica y dilataciones bronquiales segmentarias cilíndricas. No se observa imágenes de condensación. Estabilidad en el número y tamaño de los nódulos pulmonares bilaterales, el más grande de ellos mide 8 mm y se ubica en segmento superior del lóbulo inferior izquierdo (imagen 84). Ha desaparecido el nódulo subsólido del segmento anterior del lóbulo superior derecho. Superficies pleurales sin alteraciones, se ha resuelto el derrame pleural. Mínimo derrame pericárdico, de menor cuantía que en estudio previo. Corazón de tamaño normal. Leve dilatación del tronco de la arteria pulmonar, mide 31 mm de diámetro. Resto de grandes vasos mediastínicos de trayecto y calibre normales. Ateromatosis calcificada aortocoronaria y supraaórtica. Algunos linfonodos mediastínicos calcificados, sin identificarse adenopatías. No se observa lesiones óseas infiltrativas. Desviación de columna dorsolumbar levoconvexa. Costillas cervicales bilaterales, como variante anatómica. Secuela de fractura el tercero al quinto arco costales anteriores derechos, con leve esclerosis y sin desplazamiento de los segmentos óseos. Tiroides aumentada de tamaño presenta nódulos y aumento de tamaño similar a estudio previo.
Impresión: Estabilidad en número y tamaño de nódulos pulmonares control. Ha desaparecido nódulo pulmonar subsólido superior derecho. Mínimo derrame pericárdico, de menor cuantía y resolución del derrame pleural. Ateromatosis aortocoronaria. Bocio multinodular.